Informe de TC de tórax

Hallazgos:
Vía aérea principal permeable. No se observan focos de condensación. Nódulos pulmonares bilaterales, el mayor de ellos paracisural de 5 mm en el lóbulo inferior izquierdo, que han aumentado en número y tamaño. No se observa derrame pleural. Grandes vasos mediastínicos de calibre conservado. Corazón de tamaño normal. Extensas calcificaciones en plano valvular aórtico. Ateromatosis cálcica aórtica. Linfonodos mediastínicos de tamaño normal. Imagen focal esclerótica en el 5º costal posterior izquierdo, sin variaciones significativas y foco de enostosis en T9 sin variaciones. Mínimo enfisema pulmonar centro-lobulillar bilateral.

Impresión:
Pequeños nódulos pulmonares bilaterales, de leve mayor número y tamaño que en estudio previo, sugerentes de implantes secundarios. Enfisema pulmonar leve. Signos de valvulopatía aórtica. Ateromatosis cálcica aórtica.